Tomografía computada de tórax
Hallazgos: Examen limitado parcialmente por artefacto de movimiento. Árbol traqueo-bronquial principal permeable, con discreto engrosamiento parietal bronquial. Opacidades nodulares bilaterales parcialmente definidas y de bordes discretamente espiculados, algunas con componente mixto sólido y con atenuación en vidrio esmerilado periférico, no han variado significativamente de tamaño, como por ejemplo la opacidad del segmento apicoposterior del lóbulo superior izquierdo (Imagen 71) mide 17 mm. No se observa nódulos cavitados. No han aparecido nuevas opacidades nodulares. Opacidad con atenuación en vidrio esmerilado en el segmento apical del lóbulo superior derecho, sin cambios. Bandas atelectásicas bibasales sin cambios. Derrame pleural bilateral, moderado a derecha y leve a izquierda, sin cambios. Tronco de arteria pulmonar persiste aumentado de calibre, mide 38 mm y arterias segmentarias dilatadas. Catéter venoso yugular derecho con extremo distal en atrio derecho. Resto del estudio sin cambios.
Impresión: Múltiples opacidades pulmonares nodulares, sin variación con respecto a estudio previo. Cardiomegalia global severa y signos de hipertensión pulmonar. Derrame pleural moderado a derecha y leve a izquierda. Ateromatosis calcificada aórtica y de vasos coronarios.